INFORME DE TC DE TÓRAX
HALLAZGOS: Tráquea y bronquios principales permeables, de calibre normal. Pulmones poco insuflados. Extensos focos en vidrio esmerilado presentes en todos los lóbulos pulmonares, de mayor extensión en el lóbulo superior e inferior derechos. Leve enfisema paraseptal, mayor a derecha. No se observa derrame pleural ni neumotórax. No se observa linfonodos mediastínicos mayores de 10 mm. Corazón de tamaño aumentado Sin derrame pericárdico. Ateromatosis de vasos coronarios. Grandes vasos mediastínicos de trayecto y calibre normal. Ateromatosis calcificada aórtica y de vasos supraaórticos. Cambios degenerativos de columna vertebral. Múltiples exostosis óseas cuyas corticales y porciones esponjosas se continúan con la cortical ósea y esponjosa del hueso adyacente con zonas de mayor esclerosis y sin reacción perióstica, identificándose el aspecto posterior de la escápula derecha, las tercera y sexta costillas derechas y de la 2,3,4,5 costillas izquierdas. Nódulo tiroideo hipodenso en el lóbulo derecho, de 21 mm. Incidentalmente se identifican imágenes densas intra vesiculares, compatible con cálculos.
IMPRESIÓN: Hallazgos descritos descritos son altamente sugerentes de neumonía por COVID-19. Enfisema pulmonar. Aumento de tamaño de cavidades cardiacas Ateromatosis aortocoronaria y de vasos supraaórticos. Nódulo tiroideo derecho. Colelitiasis. Lesiones óseas exofíticas aspecto no agresivo que podrían corresponder a osteocondromas.